Informe de TC de tórax
Hallazgos: Tráquea y bronquios principales permeables. Extensa condensación que compromete extensamente ambos lóbulos inferiores, parcialmente el lóbulo medio y segmento posterior del lóbulo superior derecho. Moderado derrame pleural a derecha, posiblemente encapsulado en el tercio superior y posterior. Derrame pleural izquierdo de menor cuantía. Aorta y ramas principales de calibre conservado. Linfonodos mediastínicos aumentados de tamaño, midiendo hasta 13 mm de diámetro. Tubo endotraqueal con su extremo distal ubicado a 25 mm de la carina. Sonda nasoenteral con su extremo distal a nivel de antro gástrico. A nivel de aspecto superior de abdomen se identifica leve a moderada cantidad de líquido libre intraabdominal en regiones perihepáticas y principalmente periesplénica asociadas a aumento de la atenuación del tejido adiposo peri pancreático. Camaras cardiacas aumentadas de tamaño.
Impresión diagnóstica: Focos de condensación en ambas bases pulmonares, de acuerdo a lo descrito. Derrame pleural bilateral leve a izquierda y moderado a derecha, este último posiblemente encapsulado. Ascitis.